TC de tórax

Hallazgos:
Árbol traqueobronquial principal permeable. Se han resuelto los focos de condensación periféricos bilaterales y ha disminuido el vidrio esmerilado, este se distribuye en la periferia, así como en algunas zonas peribroncovasculares en los lóbulos superiores, predomina en las bases. Algunas imágenes reticulares asociadas periféricas y mínima dilatación bronquiolar. No se observa panal, tampoco nódulos de carácter sospechoso. Superficies pleurales y pericardio sin alteraciones. Corazón de tamaño normal. Grandes vasos mediastínicos de calibre normal. Ateromatosis aórtica y en el territorio de la arteria coronaria izquierda. Linfonodos mediastínicos e hiliares derechos de hasta 10 mm. No se observa lesiones óseas de aspecto destructivo en el esqueleto torácico. Acuñamiento anterior del cuerpo vertebral de T12, sin cambios. Leve aumento difuso de tamaño de la glándula tiroides. Ascenso diafragmático derecho.

Impresión:
Resolución de las condensaciones y disminución del vidrio esmerilado bilateral. Resto sin variaciones significativas.